HALLAZGOS: Aorta torácica de calibre y trayecto conservados en todos sus segmentos. Ateromatosis calcificada aorto-coronaria, con placas mixtas a nivel del arco aórtico y aorta descedente, sin estenosis significativa. No se observan imágenes aneurismáticas, flaps de disección ni hematomas intramurales. Medidas de la aorta: Segmento Medida (mm) Anillo valvular aórtico 22 Porción sinusal 34 Unión sino-tubular 27 Aorta ascendente proximal 31 Aorta ascendente distal 30 Arco aórtico transverso 29 Arco aórtico distal 27 Istmo 26 Aorta descendente 25 Arterias subclavias tortuosas, permeables. Tronco de la arteria pulmonar de 22 mm de diámetro. Corazón de tamaño normal. Adenopatías hiliares derechas de hasta 15 mm, parcialmente calcificadas y con centro hipodenso. Se observa ocupación por material de baja densidad con bronquiolitos en el bronquio basal medial para lóbulo inferior izquierdo, y su ramas que se acompaña con disminución de la densidad del segmento correspondiente, compatible con broncocele. Superficies pleurales y pericardio sin alteraciones. Árbol traqueo-bronquial principal permeable. Pulmones adecuadamente insuflados, sin imágenes de condensación ni nódulos sospechosos. Granulomas calcificados bilaterales de hasta 8 mm. Cambios degenerativos en columna dorsal.
IMPRESIÓN: Ateromatosis aorto-coronaria. Adenopatías hiliares derechas, parcialmente calcificadas, asociado a nódulos pulmonares calcificados bilaterales, compatible con enfermedad granulomatosa antigua, broncocele del lóbulo inferior derecho.